TC de tórax

Hallazgos:
Árbol tráqueo-bronquial principal permeable. Grandes vasos mediastínicos de trayecto normal. Leve dilatación focal del segmento proximal de la arteria pulmonar izquierda, inespecífica y sin cambios. Pulmones bien insuflados, sin imágenes de condensación. Nódulo pulmonar de 3 mm en segmento basal lateral del lóbulo inferior derecho (imagen 141), sin cambios. No se observa nódulos sospechosos. Banda atelectásica lingular y en el segmento medial del lóbulo medio. No se observa derrame pleural. Corazón de tamaño normal. Cambios degenerativos en columna dorsal. No se observa lesiones destructivas

Impresión diagnóstica:
Sin hallazgos patológicos.